Descripción de hallazgos:
Vía aérea principal permeable. Enfisema pulmonar paraseptal sustancial y centrolobulillar leve. No se observa focos de condensación ni en vidrio esmerilado, tampoco derrame pleural. Densidades pulmonares en banda periféricas en los lóbulos medio e inferiores. Opacidad nodular sólida en el segmento superior del lóbulo inferior derecho de aproximadamente 10 x 9 mm (imagen 168), retrae la cisura mayor derecha y el parénquima adyacente. Nódulos calcificados en lóbulos inferiores, benignos. Grandes vasos mediastínicos de calibre normal, permeables, con algunas placas de ateroma parcialmente calcificadas en aorta y troncos supraaórticos. Corazón de tamaño normal. No se observa derrame pericárdico. Marcapasos en región pectoral izquierda, con extremos de electrodos en orejuela derecha y tercio apical septal del VD. No se observaron adenopatías. Sin lesiones óseas de carácter agresivo.

Impresión:
Sin evidencias de neumonía. Opacidad pulmonar focal del lóbulo inferior derecho, de naturaleza indeterminada. Ateromatosis aórtica.